Tomografía computada de tórax

Hallazgos:
Vía aérea central permeable. Extenso vidrio esmerilado bilateral asociado a áreas de fibrosis de predominio periférico, subpleural y basal caracterizado por bronquiectasias y bronquiolectasias por tracción en ambos lóbulos inferiores y retículo intralobulillar. No se observa panalización. Corazón de tamaño normal. Pericardio sin alteraciones. Superficies pleurales sin alteraciones. Grandes vasos mediastínicos de calibre y trayecto normales. La aorta ascendente mide 29 mm y la descendente 28 mm, con algunas placas ateromatosas calcificadas en su pared. El tronco de la arteria pulmonar mide 25 mm. No se observan adenopatías mediastínicas aumentadas de tamaño. Severa dilatación del esófago torácico. Esqueleto torácico sin alteraciones.

Impresión:
Enfermedad pulmonar intersticial difusa con signos de fibrosis secundaria a colagenopatía. Dilatación esofágica en contexto de enfermedad de base. Sin variaciones significativas en comparación a exámenes previos.